TC DE TÓRAX

HALLAZGOS:
Vía aérea principal permeable. Escasas secreciones traqueales Nódulo sólido del segmento apicoposterior de lóbulo inferior izquierdo de 3 mm (Serie 2, Imagen 99). Nódulos sólidos del segmento superior del lóbulo inferior derecho de 2 mm - 4 mm (Serie 2 Imágenes 151, 171, 172, 175, respectivamente). Nódulo sólido pericisural de 6 mm del segmento basal medial del lóbulo inferior izquierdo, compatible con linfonodo intrapulmonar (Serie 2, Imagen 201). Trazas de enfisema centrolobulillar. Quiste de 10 mm del segmento basal posterior del lóbulo inferior derecho. No se observan focos de condensación. No se observa derrame pleural. Corazón de tamaño normal. No se observa derrame pericárdico. Grandes vasos mediastínicos de calibre normal. Calcificaciones parietales de la aorta. Ascenso gástrico. Esófagoestómago anastomosis permeable sin signos de recidiva local Linfonodos paraesofágico izquierdo y retrocrurales de hasta 6 mm. Esqueleto torácico sin lesiones traumáticas ni destructivas. Tiroides aumentada de tamaño, con algunos nódulos hipodensos.

IMPRESIÓN DIAGNÓSTICA:
Esófagoestómago anastomosis permeable sin signos de recidiva local. Nódulos pulmonares sólidos, indeterminados. Enfisema pulmonar. Ateromatosis aórtica. Bocio nodular.